Informe de TC de tórax

Hallazgos:
Examen limitado por artefacto de movimiento respiratorio. Vía aérea principal permeable. No se observa focos de condensación ni nódulos de morfología sospechosa. Atelectasia parcial de los lóbulos inferiores, mayor a izquierda. Leve derrame pleural bilateral, también mayor a izquierda. No se observa neumotórax. Grandes vasos mediastínicos permeables y de calibre conservado. Corazón de tamaño normal. No se observa derrame pericárdico. Dos catéteres yugulares derechos con extremo distal en vena cava superior. Pequeñas adenopatías paracardíacas derechas y prevascular izquierda, de hasta 10 mm. Sonda enteral avanzada a estómago. Sin lesiones óseas de carácter de carácter destructivo.

Impresión:
Leve derrame pleural bilateral mayor a izquierda. Pequeñas adenopatías prevascular izquierda y paracardíacas derechas.